Hallazgos:
Examen técnicamente adecuado, con buena opacificación de la arteria pulmonar y sus ramas. No se observan defectos de llene en el árbol arterial pulmonar compatibles con trombos. Tronco de arteria pulmonar de 30 mm de diámetro. Cámaras cardíacas de tamaño conservado, con relación VD/VI menor a 1. Grandes vasos mediastínicos sin alteraciones. No se observan adenopatías mediastínicas. Árbol traqueo-bronquial principal permeable. No se identifican condensaciones pulmonares. Nódulo sólido de 4 mm en el segmento superior del lóbulo inferior derecho, indeterminado. Superficies pleurales y pericardio sin alteraciones. Esqueleto torácico sin lesiones traumáticas ni destructivas.

Impresión diagnóstica:
Examen sin evidencia de tromboembolismo pulmonar. Nódulo pulmonar de 4 mm en el lóbulo inferior derecho, indeterminado.